HALLAZGOS: Examen técnicamente adecuado, con buena opacificación de la arteria pulmonar y sus ramas. Defecto de llene en rama subsegmentaria basal posterior del lóbulo inferior derecho, compatible con trombo. Tronco de la arteria pulmonar de calibre normal, mide 25 mm de diámetro. Cámaras cardiacas de tamaño conservado, con relación VD/VI < 1. Pericardio sin alteraciones. Aorta de calibre normal, con calcificaciones parietales. Masa pulmonar sólida cavitada periférica de 3 x 3,5 x 6,6 cm de diámetro que comprometen los segmentos superior y basal posterior del lóbulo inferior izquierdo, de bordes lobulados. Nódulos pulmonares sólidos de 1 cm en el segmento apicoposterior del lóbulo superior izquierdo (imagen 111), de 5 mm en el segmento anterior del lóbulo superior derecho (imagen 127) y de 7 mm en el segmento superior del lóbulo inferior derecho (imagen 134). Focos nodulares de relleno alveolar subpleurales en los lóbulos inferiores. Atelectasias subsegmentarias basales bilaterales. Tenues áreas de vidrio esmerilado y leve engrosamiento septal liso perihiliar bilateral. Opacidades lineales subpleurales bibasales, posiblemente de origen hipoventilatorio. Leve enfisema centrolobulillar y paraseptal. Múltiples adenopatías cervicales bajas, axilares derechas, paratraqueales bilaterales, subcarinales, paraaórticas, subaórticas, para-esofágicas, retrocrurales, hiliares, del ligamento gastrohepático y peripancreáticas, las de mayor tamaño subcarinales, formando un conglomerado de aproximadamente 6 cm, con áreas centrales de menor densidad. No se identifica derrame pleural ni neumotórax. Superficie pleural lisa. Árbol traqueo-bronquial principal permeable. Lesión osteolítica mal delimitada con componente de partes blandas en el aspecto lateral izquierdo del cuerpo vertebral de T8. No se identifica otras lesiones destructivas ni traumáticas. Quistes hidatídicos hepáticos parcialmente calcificados Quistes renales bilaterales.
IMPRESIÓN: Tromboembolismo pulmonar subsegmentario del lóbulo inferior derecho, sin signos de sobrecarga ventricular derecha. Neoplasia pulmonar en el lóbulo inferior izquierdo, con nódulos pulmonares bilaterales, adenopatías cervicales inferiores, hiliares y mediastínicas bilaterales, axilares derechas y retroperitoneales y lesión osteolítica vertebral dorsal, compatibles con implantes secundarios. Leve enfisema pulmonar. Compromiso intersticial perihiliar bilateral, que puede corresponder a edema o a linfangitis.